Hallazgos: Árbol traqueo-bronquial principal permeable. Pulmones sin imágenes de condensación. Pequeño nódulo pulmonar de 3 mm en el segmento basal lateral del lóbulo inferior derecho (219) sin cambios desde 2014. No se observa otros nódulos. Superficies pleurales y pericardio sin alteraciones. Corazón de tamaño normal. Calcificaciones coronarias. Pequeña calcificación de 7 mm en el tejido adiposo epipericárdico izquierdo, sin cambios. Grandes vasos mediastínicos de trayecto y calibre normales. Ateromatosis calcificada aórtica y de vasos supraaórticos. No se observa linfonodos mediastínicos aumentados de tamaño. Esqueleto torácico sin lesiones infiltrativas ni traumáticas. Cambios degenerativos de la columna dorsal. Reservorio quimioterapia en región pectoral derecho con extremo de catéter en vena cava superior. Calcificaciones puntiformes mamarias a derecha. Pequeños nódulos tiroideos.
Impresión diagnóstica: Sin evidencia de diseminación secundaria. Resto del estudio sin variaciones significativas.